Tomografía computada de tórax

Descripción de hallazgos:
Al comparar con examen del 27 de Julio las imágenes de ocupación del espacio aéreo en el lóbulo superior y segmento superior del lóbulo inferior derecho, compatible con cambios actínicos, no presentan variaciones significativas. La imagen cavitada del lóbulo superior actualmente se encuentra también rellena con líquido y actualmente se observa otra imagen hipodensa que es sugerente de un foco necrótico de morfología nodular cercano a la región apical de 1.9 cm. En el resto del parénquima pulmonar se observa compromiso enfisematoso. No se visualizan nódulos. Grandes vasos de configuración y calibre conservado. Adenopatía paratraqueal derecha sin variaciones. Corazón de tamaño normal. Engrosamiento y derrame pericárdico sin variaciones. Catéter de quimioterapia en vena cava superior. Glándulas suprarrenales normales. Engrosamiento perióstico costal derecho, que impresiona también secundarios a radioterapia.

Impresión:
Hallazgos compatibles con neumonitis actínica del lóbulo superior derecho, sin cambios significativos. Adenopatía paratraqueal derecha sin variaciones.